TC de tórax
Hallazgos: Arbol traqueobronquial principal permeable. Las estructuras vasculares mediastínicas no presentan alteraciones. No se observan linfonodos mediastínicos aumentados de tamaño. Insuflación pulmonar adecuada. No identifico nódulos pulmonares ni focos de condensación. Cámaras cardiacas de tamaño normal. Distensión del esófago.